Informe de TC de tórax

Hallazgos:
En el territorio vascular pulmonar no se observan defectos de llene que sugieran tromboembolismo. El tronco de la arteria pulmonar principal mide 27 mm. Corazón con aumento de tamaño de las aurículas. Dilatación difusa de la aorta torácica desde la región inmediatamente adyacente a la raíz aórtica y que compromete también el callado y la aorta descendente. La aorta ascendente tiene un diámetro máximo de 6 cm y la descendente 4.9 cm. Cambios ateromatosos en la pared aórtica. No se observan signos de complicación. Linfonodos mediastínicos levemente aumentados de tamaño, en particular uno superior por detrás de la traquea, de 10 mm, paraaórticos y en la ventana aortopulmonar. Traquea y bronquios permeables, de calibre conservado. No se observan focos de condensación. Pequeño nódulo pulmonar basal derecho de 7 mm, calcificado. Derrame pleural laminar bilateral. Opacidad de aspecto atelectásico basal derecho. No se observan lesiones óseas destructivas.

Impresión:
Examen negativo para tromboembolismo pulmonar. Aneurisma de aorta torácica, con diámetro máximo de 6 cm en la aorta ascendente. Linfonodos mediastínicos levemente aumentados de tamaño. Cardiomegalia. Derrame pleural bilateral laminar.